Descripción de hallazgos: Con respecto a la serie radiográfica se observa aumento de grosor y tamaño de las lesiones del segmento lateral y medial del lóbulo medio. Se observa aumento de tamaño de dos opacidades nodulares subpleurales en el lobulo inferior derecho y de uno paracisural en el segmento apicoposterior del lobulo superior izquierdo. Miden entre 4 y 5 mm de diámetro y en los controles previos eran prácticamente imperceptibles. El resto de los nódulos pulmonares visibles en exámenes previo no han variado de tamaño. Adenopatía pre vascular sin cambios así como el resto del linfonodos mediastínicos. Árbol traqueobronquial principal permeable. Dilatación del tronco de la arteria pulmonar. El defecto de llene con aspecto de trombo en arterias segmentarias del lobulo inferior derecho no presenta cambios. No han aparecido nuevas imágenes de trombo. Patrón de atenuación en mosaico en ambos pulmones. Dilatación de arterias bronquiales. Lesiones escleróticas en cuerpos vertebrales y arcos costales. Varios de ellos presentan aumento de tamaño con respecto a examen previo.
Impresión diagnóstica: Aumento de grosor y tamaño de las lesiones pulmonares del lobulo medio y de los pequeños nódulos descritos en el lobulo inferior derecho y superior izquierdo. . Aumento de tamaño lesiones escleróticas en cuerpos vertebrales y arcos costales. Signos de tromboembolismo pulmonar crónico.